Hallazgos:
Examen técnicamente limitado por artefacto de movimiento respiratorio, especialmente en lóbulos inferiores donde la arquitectura pulmonar aparece distorsionada por los movimientos. Árbol traqueo-bronquial principal permeable. Aparente engrosamiento bronquial en lóbulos inferiores. Múltiples nódulos bilaterales, de distribución peribroncovasculares mayor a derecha. No se observa condensación ni derrame pleural. Corazón de tamaño normal. No se observa derrame pericárdico. Grandes vasos mediastínicos de trayecto conservados. Aumento de calibre del tronco de la arteria pulmonar, mide 34 mm en su eje transverso. Ateromatosis cálcica en cayado aórtico, vasos supraaórticos y arterias coronarias. Aumento de las múltiples adenopatías cervicales y mediastínicas, algunas de ellas conglomeradas, los de mayor tamaño a nivel subcarinal de hasta 17 mm. Pequeña hernia hiatal por deslizamiento. Las imágenes del abdomen superior visible, se identifican múltiples adenopatías mesentéricas. Esqueleto torácico sin rasgos de fractura.

Impresión diagnóstica:
Examen técnicamente limitado. Progresión de nódulos pulmonares y engrosamiento bronquial de aspecto inflamatorio infeccioso, en segmentos evaluables. Múltiples adenopatías mesentéricas. Dilatación de la arteria pulmonar. Hernia hiatal. Ateromatosis aórtica, de los vasos supraaórticos y arterias coronarias.